Tomografía computada de tórax
Hallazgos: Tráquea y bronquios principales de calibre normal, leve engrosamiento de paredes bronquiales y algunas imágenes de impactación mucosa en lóbulos inferiores. Pulmones de volumen normal, presentando enfisema pulmonar de carácter leve, de distribución preferente centrolobulillar y heterogénea con predominio en lóbulos superiores. Tenues opacidades centrolobulillares de predominio en lóbulos superiores, y algunas opacidades nodulares irregulares especialmente en lóbulo superior derecho. Algunas áreas de retracción pleuroparenquimatosa en las cortezas. No observo áreas de condensación. No hay derrame pleural ni pericárdico. Corazón de tamaño normal. Mínima ateromatosis cálcica coronaria. Aorta ascendente de 41 mm, arco y aorta descendente de calibre normal. Arteria pulmonar de calibre conservado. Secuela de fractura osteoporótica con acuñamiento anterior de vértebra dorsal baja. En las imágenes de abdomen superior se observan varias lesiones hipodensas hepáticas compatibles con quistes, y un cálculo en el riñón izquierdo no obstructivo. Pequeña hernia hiatal por deslizamiento.
Impresión diagnóstica: Enfisema pulmonar leve, discreta bronquiolitis respiratoria, y algunas opacidades nodulares sugerentes de un componente de histiocitosis, en contexto de patología pulmonar vinculada al hábito tabáquico. Leve ectasia de aorta ascendente. Discreta ateromatosis cálcica coronaria. Pequeña hernia hiatal. Lesiones focales sugerentes de quistes hepáticos, litiasis renal izquierda.